Tomografía computada de tórax
Hallazgos: Árbol Traqueo-bronquial principal permeable. No se observa imagen de condensación ni nódulos sospechosos. Opacidades reticulares y en vidrio esmerilado sin distribución predominante zonal ni en plano. Se asocia la presencia de bronquiolectasias y bronquiectasias por tracción mayormente en bases. La distribución de las alteraciones es heterogénea. No se observan panalización. Pericardio sin alteraciones. No se aprecia derrame pleural. Tronco de la arteria pulmonar mide 31 mm. Restantes grandes vasos mediastínicos de calibre y trayecto conservados. Escasas placas calcificadas en aorta descendente y en origen del tronco celíaco. Corazón de tamaño normal. Algunas adenopatías prevasculares, epipericárdicas y paratraqueales inferiores derechas, estas últimas de hasta 13 mm y de mayor densidad Esqueleto torácico sin lesiones de aspecto infiltrativo evidente. Pequeña hernia hiatal por deslizamiento.
Impresión: Hallazgos compatibles con enfermedad pulmonar intersticial, con extensa fibrosis que plantea el diagnóstico diferencial entre UIP y una fibrosis de causa secundaria (neumonia organizada fibrosante o neumonitis por hipersensibilidad crónica). Dilatación del tronco de la arteria pulmonar. Leve ateromatosis aórtica. Hernia hiatal.